Tomografía computada de tórax

Hallazgos:
Árbol tráqueo-bronquial principal permeable. Pulmones bien insuflados, sin sombras de condensación. Nódulo de 6 mm en el segmento apicoposterior del lóbulo superior izquierdo (previamente media 8 mm). Nódulo subpleural de 5mm en la língula, sin cambios respecto a examen previo. Nódulo de 10 mm en el segmento basal posterior del lóbulo inferior izquierdo (previamente 12 mm). Nódulo poligonal de 4,4 mm en el segmento lingular inferior (media 6 mm). Nódulo de 2mm en el segmento anteromedial del lóbulo inferior izquierdo, sin cambios. Opacidades reticulares corticales en lóbulo superior derecho, sin cambios respecto a examen previo. La adenopatía paraortica descrita en examen previo (de 14 mm), prácticamente ha desaparecido. Aorta de calibre normal. No se observa derrame pleural. Corazón de tamaño normal. Cateter de quimioterapia con su extremo distal insinuandose en vena cava superior.

Impresión:
Nódulos pulmonares estables o de menor tamaño. Disminución de tamaño de adenopatia mediastínica. Opacidades reticulares probablemente secuelas actínicas, sin cambios.